TC de tórax
Hallazgos: Árbol traqueo-bronquial principal permeable. Pulmones bien insuflados. No se observa focos de condensación. Nódulo de 3 mm en segmento anterior de lóbulo superior izquierdo (imagen 135). No se observan nódulos mayores a 5 mm. Corazón con aumento de tamaño del VI. Válvula aórtica protésica. Arteria pulmonar de 30 mm de diámetro. Dilatación de la raíz aórtica, mide 44 mm en la región sinusal. Suturas en mediastino. No se observa derrame pleural ni pericárdico. No se observan masas mediastínicas ni linfonodos mediastínicos aumentados de tamaño. Resto del timo de características tomográficas normales para la edad de la paciente Esqueleto torácico óseo sin lesiones traumáticas ni destructivas. Alambres de esternotomía continuos.
Impresión: Prótesis valvular aórtica. Dilatación de la región sinusal de la aorta Arteria pulmonar levemente dilatada.